Informe de TC de tórax

Antecedentes clínicos:
Neoplasia pulmonar. Hemoptisis.

Hallazgos:
Tráquea y bronquios permeables. Moderado engrosamiento bronquial bilateral. Extenso enfisema pulmonar paraseptal y centrolobulillar sin cambios. En el lóbulo inferior izquierdo persiste una masa pulmonar descrita en estudio previo. En este control se ha agregado una opacidad peribronquial de ocupación alveolar en el segmento apicoposterior del lóbulo superior izquierdo, irregular, de densidad aumentada. En el resto del parénquima pulmonar no se observan cambios significativos, excepto por pequeñas opacidades nodulares periféricas basales izquierdas. Tronco de la arteria pulmonar normal. No se observan signos sugerentes tromboembolismo. Aorta torácica de trayecto y calibre conservado. Placas de ateroma en la pared aórtica del cayado y aorta descendente. No hay signos sugerentes de compromiso de la pared aórtica por la lesión neoplásica descrita. Arterias bronquiales con nacimiento normal, de trayecto y calibre conservado. La arteria vertebral izquierda es de leve mayor calibre que la derecha. No se observan adenopatías mediastínicas o hiliares. Estructura ósea sin lesiones destructivas o infiltrativas.

Impresión:
Lesión neoplásica en el lóbulo inferior izquierdo sin cambios significativos. No se observan signos de compromiso de la pared aórtica. Signos inflamatorios bronquiales moderados. Pequeño foco de condensación peribronquial superior izquierdo que debe estar relacionado con la hemoptisis del paciente. Enfisema pulmonar.